Tomografía computada de tórax
Descripción de hallazgos: Tráquea y bronquios principales permeables. Nódulo de 4 mm en segmento lateral del lóbulo medio. Otro nódulo alargado de 4 mm subpleural en el segmento superior del lóbulo inferior derecho. Varios nódulos parcialmente calcificados en ambos campos. No observo derrame pleural ni pericárdico. Corazón y vasos del mediastino de calibre y trayecto normal. La aorta torácica tortuosa. No hay adenopatías mediastínicas. No hay lesiones óseas sospechosas.
Impresión: Pequeños nódulos pulmonares con aspecto de linfonodos intra-pulmonares y algunos granulomas calcificados.